TC de tórax
Descripción de hallazgos: Tráquea y bronquios permeables. Importante derrame pleural derecho loculado. Condensación en el lóbulo inferior, lóbulo medio y parte también del lóbulo superior derecho. Desviación del mediastino al lado contralateral. En el hemitórax izquierdo no se observan focos de condensación. Grandes vasos de trayecto y calibre conservado. Corazón de tamaño normal. Pericardio sin alteraciones. Linfonodos mediastínicos paratraqueales aumentados de tamaño.
Impresión diagnóstica: Derrame pleural derecho masivo, loculado. Condensación de gran parte del pulmón derecho. Adenopatías mediastínicas reactivas.